Tomografía computada de tórax
Descripción de hallazgos: Examen técnicamente adecuado, con buena opacificación de la arteria pulmonar y sus ramas. No se observan defectos de llene en el árbol arterial pulmonar compatibles con trombos. Tronco de la arteria pulmonar de calibre normal, mide 21 mm de diámetro a nivel de la bifurcación. Cámaras cardiacas de tamaño conservado, sin desviación del septo, con relación VD/VI < 1. No se observa derrame pericárdico. Aorta de calibre normal, permeable. Superficies pleurales y pericardio sin alteraciones. No se observa derrame pleural. Árbol traqueo-bronquial principal permeable. No se observan imágenes de condensación. Nódulo de 4 mm en el segmento basal lateral del lóbulo inferior izquierdo, sin cambios respecto al estudio previo. No se observan linfonodos aumentados de tamaño. Esqueleto torácico sin lesiones de aspecto agresivo. secuela traumática del tercer arco costal lateral izquierdo. Muy pequeña hernia hiatal por deslizamiento.
Impresión: Examen sin evidencias de tromboembolismo pulmonar.